TOMOGRAFÍA COMPUTADA DE TÓRAX

HALLAZGOS:
Árbol traqueo-bronquial principal permeable. Imagen residual del lóbulo superior izquierdo sin cambios. Nódulo en vidrio esmerilado de 5 mm en el lóbulo medio (imagen 140) y pequeño nódulo de 2 mm en segmento anterior del lóbulo superior derecho (imagen 111), sin variaciones. Superficies pleurales sin alteraciones. Escaso derrame pericárdico. Corazón de tamaño normal. Principales vasos mediastínicos de calibre conservado. Como variante anatómica se observa una arteria subclavia derecha aberrante con curso retroesofágico. No se observa adenopatías mediastínicas. No se identifica lesiones óseas traumáticas o destructivas en el esqueleto visualizado. Ascenso del hemidiafragma izquierdo. Reservorio de quimioterapia en el espacio subcutáneo pectoral izquierdo, con en el extremo distal del catéter en la vena cava superior.

IMPRESIÓN DIAGNÓSTICA:
Lesión residual paramediastínica del LSI sin cambios. Nódulo pulmonar en el lóbulo medio sin variaciones. Escaso derrame pericárdico.